TC DE TÓRAX

DESCRIPCIÓN DE HALLAZGOS:
Enfisema centro lobulillar y paraseptal. Pequeño nódulo pulmonar calcificado de 3 mm de diámetro en el segmento superior del lóbulo inferior derecho de aspecto benigno. El árbol traqueo bronquial principal se observa permeable. Las estructuras vasculares mediastínicas no presentan alteraciones salvo algunas placas calcificadas en las paredes del arco aórtico y en la emergencia de la arteria subclavia izquierda. No se observa linfonodos mediastínicos aumentados de tamaño. Cámaras cardiacas de tamaño normal. Calcificaciones en arterias coronarias.

IMPRESIÓN:
Enfisema pulmonar. No se observa signos de diseminación intra toráxica de su enfermedad de base.